INFORME DE TC DE TÓRAX
DESCRIPCIÓN DE HALLAZGOS: Árbol traqueo-bronquial principal permeable. No se observan imágenes de condensación ni nódulos pulmonares de carácter sospechoso. Leve enfisema paraseptal y centrolobulillar predominantemente en ambos lóbulos superiores. Atelectasias subsegmentarias en ambos lóbulos inferiores y língula. No se observa derrame pleural ni neumotórax. Superficie pericárdica sin alteraciones. Corazón de tamaño normal. Grandes vasos mediastínicos de trayecto y calibre normales. No se observan linfonodos mediastínicos aumentados de tamaño. Fracturas costales en el aspecto lateral del 3°, 5°, 6°, 7°, 8° y 9° arcos costales derechos y 4°, 5°, 6°, 7° y 8° arcos costales izquierdos. Fractura de la apófisis transversa izquierda de L1 y bilateral de L2. Fractura por aplastamiento del cuerpo vertebral L2. IMPRESION: Múltiples f
IMPRESIÓN: Fractura por aplastamiento del cuerpo vertebral L2. Fracturas de apofisis transversa izquierda de L1 y bilateral de L2. Leve enfisema pulmonar. Hernia hiatal.